Hallazgos:
Árbol tráqueo bronquial principal permeable. La opacidad en vidrio esmerilado con componente sólido del segmento apicoposterior del lóbulo superior izquierdo mantiene similar tamaño y forma respecto de estudios previos, sin cambios. Los nódulos en el lóbulo inferior izquierdo, en el segmento anterior del lóbulo superior derecho y en el segmento lingular, conocidos, se mantienen sin variaciones. No han aparecido nuevos nódulos. No se observa condensaciones. Superficies pleurales y pericardio sin alteraciones. Corazón de tamaño normal. Calcificaciones en vasos coronarios. Grandes vasos mediastínicos de trayecto y calibre normales. Placas calcificadas en el arco aórtico y en la aorta descendente. No se observa linfonodos mediastínicos de tamaño aumentado. Esqueleto torácico sin lesiones destructivas evidentes. Leve disminución de altura anterior del cuerpo vertebral L1. Disminución difusa de la densidad hepática, compatible con esteatosis.

Impresión diagnóstica:
Nódulos pulmonares sin cambios respecto de estudios previos. Ateromatosis aorto-coronaria.